Hallazgos: Árbol traqueo-bronquial principal permeable. Secreciones en el lumen de la tráquea y en bronquio fuente derecho. Engrosamiento moderado difuso de las paredes bronquiales. Atrapamiento aéreo de forma difusa en adquisición espirativa. No se observa imágenes de condensación. Nódulo paracisural del lóbulo inferior derecho de 3 mm (imagen 171). Moderado enfisema pulmonar bilateral de predominio centrolobulillar, mayor en los lóbulos superiores. Superficies pleurales y pericardio sin alteraciones. No se observa cisuras accesorias ni cisuras incompletas. Corazón de tamaño normal. Calcificaciones de la válvula aórtica. Grandes vasos mediastínicos de trayecto y calibre normales. Ateromatosis aórtica y de vasos supraaórticos No se observa linfonodos mediastínicos aumentado de tamaño. Esqueleto torácico sin lesiones traumáticas ni destructivas.
Impresión: Signos de enfermedad de la vía aérea, con elementos de bronquiolitis constrictiva. Enfisema pulmonar moderado. Nódulo pulmonar derecho de naturaleza indeterminada. Ateromatosis aórtica y de vasos supraaórticos.